Informe de TC de tórax

Hallazgos:
Vía aérea principal permeable. Extensos focos de condensación bilaterales de mayor cuantía en segmentos basales y mediales de los lóbulos inferirores. Derrame pleural bilateral leve, de mayor cuantía a izquierda. No se observa neumotórax. Defectos de llene hipodensos y centrales, en las ramas de las arterias pulmonares para los segmentos anterior, posterior y apical del LSD y para el segmento basal posterior del LID. El tronco de la arteria pulmonar mide 31 mm de diámetro. Se observa un trombo en su rama derecha. Resto de grandes vasos mediastínicos de trayecto y calibre normales. Calcificaciones parietales aórticas. Cámaras cardiacas de tamaño conservado con relación VD/VI < 1. Ateromatosis coronaria. Pericardio sin alteraciones evidentes. Linfonodos paracardíacos derechos aumentados de tamaño, de 6 mm. No se observa otros linfonodos mediastínicos aumentados de tamaño. Esófago dilatado con abundante contenido líquido en su interior. Esqueleto torácico sin lesiones traumáticas ni infiltrativas. Tiroides aumentada de tamaño, con nódulos bilaterales hipodensos.

Impresión:
Tromboembolismo pulmonar derecho de aspecto reciente. Focos de condensación bilaterales, de predominio en lóbulos inferiores. Considerar origen aspirativo. Derrame pleural bilateral. Leve dilatación del tronco de la arteria pulmonar. Ateromatosis aortocoronaria. Bocio nodular. Adenopatías paracardíacas derechas.